TC DE TÓRAX

HALLAZGOS:
Árbol tráqueo-bronquial principal permeable. Leve engrosamiento difuso de las paredes bronquiales, más prominentes hacia los segmentos basales. Secreciones en bronquio fuente derecho. Mayor extensión de las opacidades en vidrio esmerilado periféricas parcheadas de los segmentos basales del lóbulo inferior izquierdo y aparición de otros focos de similares características en segmentos basales del lóbulo inferior derecho derecho. No se observa panal ni bronquiectasias por tracción. Atelectasias subsegmentarias bibasales. No se observa condensaciones ni nódulos pulmonares mayores a 5 mm. No se observa derrame pleural. Corazón de tamaño normal, sin derrame pericárdico. Grandes vasos mediastínicos de calibre normal. Arteria subclavia derecha de curso aberrante, como variante anatómica. Extensa ateromatosis cálcica aórtica, que se extiende hacia los troncos supraaórticos y de las arterias coronarias. No se observan linfonodos mediastínicos aumentado de tamaño. Espondilosis dorsal multisegmentaria. Fractura consolidada del 7º, 9º, 10º arco costal posterior izquierdo. Pseudoartrosis del octavo arco costal posterior izquierdo, que determina leve herniación del parénquima pulmonar adyacente. En las imágenes del abdomen superior se identifican cálculos en vesícula biliar y lesión exofítica hipodensa del riñón izquierdo, que mide 105 mm en su eje mayor, sin cambios significativos.

IMPRESIÓN DIAGNÓSTICA:
Aumento de las opacidades en vidrio esmerilado del lóbulo inferior izquierdo y aparición en el lóbulo inferior derecho, lo que puede corresponder a una enfermedad pulmonar intersticial. Resto sin cambios significativos.